TOMOGRAFÍA COMPUTADA DE TÓRAX
HALLAZGOS: Árbol tráqueo-bronquial principal permeable. Atelectasias subsegmentarias mediales del lóbulo medio, lingulares inferiores y basal posterior izquierdo. No se observa focos de condensación. No se observa derrame pleural ni neumotórax. No se identifica nódulos mayores de 4 mm. Corazón de tamaño normal. No se observa derrame pericárdico. Grandes vasos mediastínicos de calibre y trayecto normales. No se observa linfonodos hiliares ni mediastínicos aumentados de tamaño. Esqueleto torácico sin alteraciones significativas.
IMPRESIÓN: Examen sin hallazgos significativos.